INFORME DE TC DE TÓRAX
DESCRIPCIÓN DE HALLAZGOS: Árbol tráqueo-bronquial principal permeable. Calcificaciones de algunos cartílagos traqueales Elongación de la aorta, con calcificaciones parietales en arco aórtico y en arterias coronarias. Condensación en segmento anterior de lóbulo superior derecho, con broncograma aéreo e imágenes en vidrio esmerilado adyacente. Nódulo de densidad aumentada de superficie lobulada, regular de 8.6mm de diámetro mayor. Granuloma cálcico en basal anterior derecho, benigno. Bandas atelectásicas bibasales subsegmentarias. No se observa derrame pleural. No se observa linfonodos mediastínicos aumentados de tamaño. Corazón de tamaño normal. Imágenes de densidad adiposa sobre ambos hemidiafragmas, que corresponden a hernias de Bochdalek. Espondilosis , osteopenia y disminución de altura de cuerpos vertebrales de columna dorsal.
IMPRESIÓN DIAGNÓSTICA: Condensación en el segmento anterior del lóbulo superior derecho. Hernia de Bochdalek bilateral. Aterosclerosis aórtica y coronaria.